TOMOGRAFÍA COMPUTADA DE TÓRAX

HALLAZGOS:
Pequeño flap de disección en la arteria mesentérica superior y otro en aorta descendente, este ultimo asociado a pequeño saliente de perfil posiblemente secuala de ulcera penetrante. Algunas placas de ateroma parcialmente calcificadas aórticas y en arterias coronarias. Placa hipodensa de bordes regulares en la aorta ascendente. Medidas de aorta: Segmento Medida (mm) Anillo valvular aórtico 27 x 19 Porción sinusal 50 Unión sino-tubular 50 Aorta ascendente 42 Arco aórtico transverso 28 Istmo 30 Aorta descendente 29 Aorta a la altura del tronco celíaco 24 Aorta a la altura de la arteria mesentérica superior 20 Aorta a la altura de las arterias renales 17 Aorta infrarrenal 16 Tronco de la arteria pulmonar de 21 mm de diámetro. Corazón de tamaño normal. Linfonodos mediastínicos de tamaño normal. Superficies pleurales y pericardio sin alteraciones. Árbol traqueo-bronquial principal permeable. Pulmones adecuadamente insuflados, sin imágenes de condensación. Pequeños nódulos pulmonares menores a 4 mm en el LSD (imagen 89) y en el LID (imagen 81) Nódulos tiroideos hipodensos bilaterales, el mayor de ellos a derecha mide 7 mm. Esqueleto torácico sin lesiones.

IMPRESIÓN:
Dilatación de la raíz aórtica y aorta ascendente, con pérdida de la diferenciación sinotubular. Ateromatosis aórtico-coronaria. Flap de disección focal de la arteria mesentérica superior y aorta descendente. Nódulos pulmonares derechos, de naturaleza indeterminada. Nódulos tiroideos bilaterales.